TC DE TÓRAX

HALLAZGOS:
Árbol traqueo-bronquial principal permeable. No se observa focos de condensación. En segmento anterior de lóbulo superior izquierdo se observa nódulo solido de 7 mm de diámetro (imagen 84), de contorno bien delimitado, homogéneo, sin calcificaciones. Banda atelectásica en segmento anterior de lóbulo superior derecho. Corazón de tamaño normal. Grandes vasos mediastínicos de trayecto y calibre conservado. No se observa linfonodos mediastínicos mayores a 10 mm. Esqueleto torácico sin lesiones agresivas ni traumáticas.

IMPRESIÓN:
Nódulo pulmonar en lóbulo superior izquierdo de naturaleza indeterminada.